TOMOGRAFÍA COMPUTADA DE TÓRAX
DESCRIPCIÓN DE HALLAZGOS: Persiste dilatación bronquial en el segmento superior del lóbulo inferior izquierdo y lóbulo medio con imágenes de impactación mucosa en este último de similares características que en el estudio previo. Actualmente se ha agregado moderado engrosamiento bronquial en el lóbulo inferior derecho con condensación en el segmento posterior del lóbulo inferior y aumento de densidad en vidrio esmerilado adyacente y algunos nódulos centro lobulillares, compatibles con compromiso infeccioso. Focos de menor densidad en el parénquima pulmonar, algo más evidente a derecha compatible con cambios obstructivos de la vía aérea distal. Granuloma calcificado en el lóbulo superior izquierdo. No se observa derrame pleural. Grandes vasos de calibre y trayecto conservado. Ateromatosis aórtica y de arterias coronarias. Corazón de tamaño normal. Pericardio sin alteraciones. Linfonodos hiliares y mediastínicos normales. Aumento difuso de tamaño de la glándula tiroides con una gruesa calcificación en el lóbulo derecho.
IMPRESIÓN DIAGNÓSTICA: Bronquiectasias sin cambios al comparar con estudio anterior. Signos de compromiso infeccioso en el lóbulo inferior derecho. Signos de obstrucción de la vía aérea distal. Ateroesclerosis aórtica y de arterias coronarias. Bocio.